DESCRIPCIÓN DE HALLAZGOS: Árbol tráqueo-bronquial principal permeable. Grandes vasos mediastínicos de trayecto y calibre normales. Aorta ascendente mide 35 mm y su porción descendente alcanza los 29 mm. Tronco de arteria pulmonar de calibre normal mide 23mm. Calcificaciones parietales aorticas. Pulmones bien insuflados, sin imágenes de condensación. Nódulo de 4mm en el segmento basal lateral del LII, sin variaciones respecto a exámenes previos. No se observa derrame pleural. No se observa linfonodos mediastínicos aumentados de tamaño. Corazón de tamaño normal. No se observa derrame pericárdico.
IMPRESIÓN DIAGNÓSTICA: Nódulo pulmonar estable. Aterosclerosis aortica. Resto sin variación.